Informe de TC de tórax

Hallazgos:
Examen técnicamente adecuado, con buena opacificación de la arteria pulmonar y sus ramas. No se observan defectos de llene en el árbol arterial pulmonar compatibles con trombos. Tronco de la arteria pulmonar de 25 mm de diámetro. Cámaras cardiacas de tamaño conservado, con relación VD/VI < 1. Grandes vasos mediastínicos sin alteraciones. No se observan linfonodos mediastínicos aumentados de tamaño. Superficies pleurales y pericardio sin alteraciones. Árbol traqueo-bronquial principal permeable. No se observan imágenes de condensación ni nódulos mayores a 4 mm. Atelectasias subsegmentarias bibasales. Esqueleto torácico sin lesiones traumáticas ni infiltrativas evidentes. Hernia hiatal por deslizamiento. Imágenes puntiformes con atenuación de aire en el lóbulo hepático izquierdo, sugerentes de aerobilia. Lesión periampular descrita en examen previo.

Impresión:
Examen sin evidencias de tromboembolismo pulmonar. Hernia hiatal. Posible aerobilia en ramas para el lóbulo hepático izquierdo.